TC de tórax

Descripción de hallazgos:
Árbol traqueobronquial principal permeable. No se observan focos de condensación. Nódulo subsólido de 5 mm del segmento apical del LSD (imagen 25), sin cambios significativos de tamaño ni densidad. Otras escasas opacidades nodulares en vidrio esmerilado bilaterales de entre 3 y 4 mm, de predominio en lóbulo superior derecho, no han variado significativamente. Tampoco han aparecido nuevos nódulos. Finas bandas atelectásicas subsegmentarias bibasales. Corazón de tamaño normal. Grandes vasos mediastínicos de trayecto y calibre habitual. Placas calcificadas aórticas y en vasos supraaórticos. No se aprecia derrame pleural. Derrame pericárdico leve, sin variación significativa. No han aparecido adenopatías en el mediastino. Pequeño linfonodo paracardíaco derecho de 5 mm, sin cambios. Fractura del cuerpo vertebral L1, de aspecto secundario.

Impresión:
Pequeños nódulos pulmonares sólidos, con uno de mayor tamaño en el lóbulo superior derecho, sin cambios significativos. Fractura del cuerpo vertebral de L1, de aspecto secundario. Leve derrame pericárdico, sin cambios. Ateromatosis aórtica y de vasos supraaórticos.